Hallazgos: Árbol tráqueo-bronquial principal permeable. Grandes vasos mediastínicos de trayecto y calibre normal, permeables. Aorta con calcificaciones parietales. Placas pleurales calcificadas bilaterales en segmentos anteriores de ambos lóbulos superiores, la mayor a derecha de aproximadamente 28 mm en su eje mayor, sin cambios respecto a examen previo. Nódulo pulmonar de 3 mm en el segmento apical del lóbulo superior derecho, sin cambios. Atelectásias subsegmentarias basales izquierdas. No se observa derrame pleural. No se observa linfonodos mediastínicos aumentados de tamaño. Corazón de tamaño normal. Hernia hiatal por deslizamiento. Reservorio de quimioterapia derecho con extremo distal insinuado en aurícula derecha.
Impresión: Nódulo pulmonar y placas pleurales sin variaciones respecto a examen previo. Hernia hiatal por deslizamiento.